DESCRIPCIÓN DE HALLAZGOS: Vía aérea central permeable. Disminución de volumen del segmento anterior del lóbulo superior izquierdo y de la língula, con bandas atelectásicas subsegmentarias retractiles, pequeñas calcificaciones nodulares de hasta 6mm y bronquiectasias cilíndricas, hallazgos de aspecto cicatricial. No se observan focos de condensación ni nódulos sospechosos. Superficies pleurales y pericardio sin alteraciones. Corazón de tamaño normal. Grandes vasos mediastínicos de calibre normal. Origen de la arteria carótida común izquierda desde el tronco arterioso braquiocefálico derecho como variante anatómica. Linfonodos calcificadas paratraqueales superiores e inferiores, prevasculares, paraaórticos, subcarinales e hiliares izquierdos. No identifico adenopatías axilares izquierdas. No se identifica lesiones óseas destructivas en esqueleto torácico. No se observa la glándula tiroides.
IMPRESIÓN: Estudio sin evidencia de diseminación torácica. Disminución de volumen del lóbulo superior izquierdo y de la língula, asociado a bronquiectasias y nódulos calcificados, de aspecto secuelar.